Tomografía computada de tórax
Hallazgos: Examen técnicamente adecuado, con buena opacificación de la arteria pulmonar y sus ramas. No se observa defectos de llene en el árbol arterial pulmonar compatibles con trombos. Tronco de la arteria pulmonar de 26 mm de diámetro. Cámaras cardiacas de tamaño conservado, con relación VD/VI < 1. Restantes vasos mediastínicos sin alteraciones. Ateromatosis de aorta. Se observan dos linfonodos paraesofagicos izquierdos aumentados de tamaño, midiendo 11 mm en su diámetro. No se observan otros linfonodos mediastínicos aumentados de tamaño. Superficies pleurales y pericardio sin alteraciones. Árbol traqueo-bronquial principal permeable. Pequeño broncolito en el segmento apical del lóbulo superior derecho Pulmones sin imágenes de condensación . Nódulo sólido de 4 mm en el segmento apicoposterior de lóbulo superior izquierdo (imagen 43). Quiste pulmonar en el segmento basal anteromedial del LII de 15 mm. Densidades lineales en los lóbulos superiores, de aspecto residual, a derecha asociadas a tenue patrón de atenuación en mosaico del parénquima. Disminución de altura de las plataformas superiores de cuerpos vertebrales dorsales y lumbares, destacando acuñamiento de T5 y T6.
Impresión diagnóstica: Examen sin evidencias de tromboembolismo pulmonar. Pequeño nódulo pulmonar izquierdo de naturaleza indeterminada. Algunos signos sugerentes de bronquiolitis constrictiva en el lóbulo superior derecho. Linfonodos paraesofagicos levemente aumentados de tamaño. Ateromatosis aortica.